Hallazgos:
Tráquea y bronquios permeables. Los pequeños nódulos pulmonares visualizados en estudio anterior no presentan cambios. Adyacente al nódulo derecho observa actualmente otro nódulo que mide 4 mm, paracisural (imagen 67). No se observan focos de condensación o derrame pleural. Corazón y grandes vasos sin cambios. Catéter venoso con extremo en aurícula derecha. No se observan adenopatías mediastínicas o hiliares. Estructura ósea sin lesiones.

Impresión:
Pequeños nódulos pulmonares sin cambios al comparar con estudio previo. Pequeño nódulo paracisural derecho, que no estaba presente estudio anterior, posiblemente corresponde a un linfonodo Por seguridad se sugiere controlar con examen sin uso de contraste.